Tomografía computada de tórax
Hallazgos: Árbol traqueo-bronquial principal permeable. Tubo orotraqueal a 17mm de la carina. Condensaciones en ambos lóbulos inferiores y en los segmentos posterior y ápico posterior de los lóbulos superiores, asociado a vidrio esmerilado difuso bilateral, con escasas áreas de respeto del parénquima pulmonar, principalmente hacia los ápices. No se observa derrame pleural. Superficie pericárdica dentro de límites normales. Corazón levemente aumentado de tamaño. Grandes vasos mediastínicos de trayecto y calibre normales. Algunas calcificaciones parietales aórticas y coronarias. No se observan linfonodos mediastínicos aumentados de tamaño. Vía venosa central aparentemente con dirección hacia la yugular derecha.
Impresión diagnóstica: Condensación pulmonar multifocal asociada a vidrio esmerilado difuso bilateral. Considerar origen inflamatorio infeccioso o un distrés respiratorio.